Tomografía computada de tórax
Hallazgos: Árbol tráqueo-bronquial principal permeable. Grandes vasos mediastínicos de trayecto y calibre normal. Pulmones bien insuflados. En el segmento posterior del lóbulo superior derecho se observa un nódulo subsólido mixto que mide 13 x 7 mm, . No se observa otros nódulos ni focos de condensación. No se observa derrame pleural. Linfonodos mediastínicos menores a 10 mm. Corazón de tamaño normal.
Impresión: Nódulo mixto del lóbulo superior derecho. Se sugiere control en un plazo de 1 a 3 meses y si persiste considerarlo lesión sospechosa de neoplasia.